TC DE TÓRAX
HALLAZGOS: Árbol traqueo-bronquial principal permeable. Atelectasias subsegmentarias basales derechas y segmentarias de los segmentos basal posterior y basal lateral del lóbulo inferior izquierdo. Leve derrame pleural bilateral mayor a izquierda, con foco de condensación atelectásico. Corazón de tamaño normal. Grandes vasos mediastínicos de trayecto y calibre normales. Ateromatosis aorto-coronaria y de vasos supraaórticos. Calcificaciones del plano valvular aórtico. Adenopatía hiliar derecha de hasta 17 mm. No se observan otros linfonodos mediastínicos aumentados de tamaño. Pequeña burbuja aérea, de aspecto residual en el mediastino, en ubicación retrocrural izquierda. Esqueleto torácico sin lesiones.
IMPRESIÓN: Leve derrame pleural bilateral mayor a izquierda asociado a foco de condensación atelectásico.. Atelectasias subsegmentarias basales derechas y segmentarias basal lateral y posterior del lóbulo inferior izquierdo. Ateromatosis aorto-coronaria y de vasos supraaórticos. Adenopatía hiliar derecha aislada, inespecífica.